Hallazgos: Pequeño traqueocele derecho. No se observan nódulos pulmonares. Superficies pleurales normales, sin derrame. Dilatación de aorta ascendente, con un diámetro máximo de 5.1 cm. La porción sinusal mide 4.2 y la unión sino tubular 3.6 cm, diámetros sin cambios al comparar con estudio de octubre del 2010. Corazón de tamaño normal. No se observan linfonodos hiliares o mediastínicos aumentados de tamaño. Linfonodos cervicales inferiores de tamaño normal. Cambios post quirúrgicos en la región esofágica inferior, con elementos de sutura a este nivel, sin engrosamientos parietales ni masas.
Impresión: Ca gástrico operado. Examen sin evidencias de diseminación secundaria intratorácica. Aneurisma de aorta ascendente. Cambios post quirúrgicos esofágicos.